Descripción de hallazgos:
Árbol traqueo-bronquial principal permeable. Pequeña imagen nodular de 3 mm en la porción proximal del bronquio fuente izquierdo que pudiera corresponder a secreciones. Áreas de enfisema paraseptal bilateral. No se observan focos de condensación. Pequeña banda atelectásica en lóbulo inferior izquierdo. Nódulo en vidrio esmerilado de 7 mm en segmento anterior del lóbulo superior derecho (imagen 115). No se observa derrame pleural ni neumotórax. Corazón de tamaño normal. Derrame pericárdico leve. Calcificaciones en arterias coronarias. Grandes vasos mediastínicos de calibre y trayecto habitual. Ateromatosis cálcica en arco aórtico. Linfonodos mediastínicos de tamaño normal. Nódulo tiroideo derecho hiperdenso de 8 mm. Hernias diafragmáticas posteriores bilaterales con contenido adiposo.

Impresión:
Nódulo en vidrio esmerilado en lóbulo superior derecho de naturaleza indeterminada. Enfisema pulmonar leve. Leve derrame pericárdico. Ateromatosis cálcica aórtica y de arterias coronarias.